TOMOGRAFÍA COMPUTADA DE TÓRAX

DESCRIPCIÓN DE HALLAZGOS:
Se logra adecuada representación de tronco de arteria pulmonar y sus ramas hasta nivel subsegmentario. No se identifican defectos de llene sugerentes de trombosis. El tronco de la arteria pulmonar es de calibre conservado, mide 22mm. Se observa aumento de tamaño de cavidades cardiacas derechas. Aorta de calibre conservado. Árbol tráqueo-bronquial principal permeable. Condensación con broncograma aereo de ambos lóbulos inferiores, asociado a focos de atenuación en vidrio esmerilado bilaterales difusos. No se observa derrame pleural ni neumotórax. No se observa linfonodos mediastínicos aumentados de tamaño. Tubo traqueal con extremo distal ubicado a 2 cm de la carina.

IMPRESIÓN:
Examen sin evidencias de TEP Focos de condensacion bibasales. Signos de sobrecarga de cavidades derechas.